Tomografía computada de tórax
Hallazgos: Vía aérea principal permeable. No se observa focos de condensación ni nódulos pulmonares. Tampoco derrame pleural. Grandes vasos mediastínicos permeables y de calibre normal, placas de ateroma calcificadas y no calcificadas aórticas, con una placa de 16 mm, de aspecto vulnerable hipodensa en el arco. Menor calibre de la vena yugular interna izquierda, puede reflejar secuela de trombosis o hipoplasia. Corazón con aumento de tamaño de las cámaras derechas. No se observa derrame pericárdico. Pequeña hernia hiatal por deslizamiento. No se observaron adenopatías. Cambios degenerativos vertebrales, no se observan lesiones óseas de carácter agresivo.
Impresión diagnóstica: Ateromatosis aórtica. Dilatación de cámaras cardíacas derechas. Hernia hiatal.